TC de tórax

Antecedentes clínicos: Mesotelioma peritoneal operado. Se encuentra con tomografías previas para comparar, más reciente de noviembre de 2016. Hallazgos Pared anterior bronquial principal permeable. No se observan imágenes de condensación. Pequeña opacidad nodular de 4 mm parcialmente delimitada en segmento anterior del lóbulo superior izquierdo (imagen 95), presente previamente y sin cambios. Finas bandas atelectasias bibasales Superficies pleurales y pericardio sin alteraciones. Corazón de tamaño normal. Aorta de calibre conservado, con aparente dilatación aneurismática del seno de valsalva derecho. Tronco de la arteria pulmonar de calibre conservado. Leve dilatación de una arteria bronquial, con origen a nivel de la pared lateral derecha de la aorta descendente. No se observan linfonodos mediastínicos aumentados de tamaño. Esqueleto torácico de aspecto agresivo.

Impresión diagnóstica:
Control de mesotelioma peritoneal operado. Pequeña opacidad nodular en el lóbulo superior izquierdo, sin variaciones.